Tomografía computada de tórax
Hallazgos: Árbol traqueo-bronquial principal permeable. Cambios postquirúrgicos de lobectomía inferior derecha. El enfisema pulmonar se mantiene sin cambios. No observo focos de condensación ni nódulos sospechosos. No se observa derrame pleural ni engrosamientos pleurales. Corazón y grandes vasos mediastínicos sin cambios. No observo linfonodos hiliares o mediastínicos aumentados de tamaño. Bocio multinodular sin cambios. No observo lesiones óseas traumáticas o destructivas.
Impresión: Seguimiento de neoplasia pulmonar operada. Examen sin cambios significativos respecto a estudio previo.